Tomografía computada de tórax
Hallazgos: Vía aérea central principal permeable. Traqueocele paratraqueal derecho de 23 mm, sin signos de complicación. No se identifican focos de condensación. Escasos pequeños nódulos pulmonares sólidos bilaterales menores de 3 mm (ejemplos imágenes 81 y 108 en lóbulo superior izquierdo e imagen 121 en lóbulo superior derecho). Granuloma calcificado lingular, benigno. Grandes vasos mediastínicos de calibre conservado. Tronco de la arteria pulmonar de calibre normal, mide 27 mm. Calcificaciones parietales aórticas y en arterias coronarias. Corazón de tamaño normal. Pericardio fino, con mínima cantidad de líquido pericárdico. No se observa derrame pleural. Linfonodos mediastínicos menores de 10 mm, con algunos calcificados subcarinales e hiliares bilaterales. Esqueleto torácico sin lesiones agresivas. Aumento de la cifosis dorsal y cambios degenerativos multisegmentarias.
Impresión: Pequeños nódulos pulmonares, indeterminados. Ateromatosis aortocoronaria.